DESCRIPCIÓN DE HALLAZGOS: Árbol traqueo-bronquial principal permeable. Atelectasias subsegmentarias basales posteriores derechas. No se observa imágenes de condensación. Nódulo ovalado en el segmento basal lateral izquierdo (178), mide 5 mm. Pequeño granuloma calcificado en el segmento ápico posterior izquierdo (61) No se observa derrame pleural, ni neumotórax. Corazón de tamaño normal. No se observa derrame pericárdico. Grandes vasos mediastínicos de trayecto y calibre conservados. No se observan linfonodos mediastínicos aumentados de tamaño. Parrilla costal sin fracturas desplazadas. En las imágenes del abdomen superior se identifica material de sutura de cambios postquirúrgicos de gastrectomía en manga. En relación al omento mayor se identifican tres imágenes ovaladas, de densidad metálica, de hasta 4 mm. Clips quirúrgicos en lecho vesicular.
IMPRESIÓN: Nódulo pulmonar izquierdo, de aspecto indeterminado.